Informe de TC de tórax

Antecedentes clínicos:
Tabaquismo, insuficiencia cardíaca congestiva. Infarto cardíaco antiguo, baja de peso, sospecha de neoplasia.

Hallazgos:
Vía aérea principal permeable. Focos de condensación peribroncovasculares en los lóbulos superiores. Derrame pleural bilateral moderado, con densidad de agua, sin signos de organización. Placas pleurales calcificadas bilaterales en los segmentos posteriores de los lóbulos superiores y superiores de los lóbulos inferiores. Atelectasia parcial de los lóbulos inferiores y el lóbulo medio. Grandes vasos mediastínicos permeables y de calibre conservado. Placas de ateroma parcialmente calcificadas aórticas y en los troncos supraaórticos, algunas hipodensas de superficie muy irregular en la aorta descendente y en el arco. Corazón aumentado de tamaño en forma global, con adelgazamiento y dilatación septoapical en el VI. Calcificaciones en arterias coronarias. No se observa derrame pericárdico ni adenopatías mediastínicas. Signos de edema del tejido adiposo subcutáneo de la pared torácica. Acuñamiento del cuerpo vertebral L1.

Impresión:
Moderado derrame pleural bilateral. Focos de condensación de los lóbulos superiores. Placas pleurales calcificadas bilaterales. Cardiomegalia y secuela isquémica septoapical del VI.